INFORME DE TC DE TÓRAX
HALLAZGOS: Árbol traqueo-bronquial principal permeable. Han aumentado de tamaño los nódulos pulmonares más significativos, a modo de ejemplo en el lóbulo superior derecho de 8mm (imagen 166, antes de 7 mm), lóbulo medio de 9 mm (imagen 218, antes de 7 mm), lóbulo inferior derecho de 7 mm (imagen 262, antes de 5 mm), lóbulo superior izquierdo de 8 mm (imagen 138, antes de 6 mm), nódulo sólido cavitado en el segmento basal posterior y otro sólido en el segmento superior del lóbulo inferior izquierdo ambos de 7 mm (imagen 116 y 263, antes de 6 mm). También se han hecho evidentes algunos pequeños nódulos de que actualmente miden hasta 4 mm, por ejemplo en segmento posterior del lóbulo inferior derecho (imagen 254), en língula (imagen 159), lóbulo inferior izquierda (imagen 256). Persisten las opacidades nodulares subpleurales y paracisurales (imágenes 103, 132, 151, 162, 212, 244, 268,) sin cambios significativos. Fina banda atelectásica en el segmento basal posterior del lóbulo inferior izquierdo Pericardio sin alteraciones. Corazón de tamaño normal. Grandes vasos mediastínicos de calibre y trayectos normales. No se observan linfonodos mediastínicos aumentados de tamaño. Esqueleto torácico sin lesiones traumáticas ni infiltrativas evidentes. Reservorio de quimioterapia en región pectoral izquierda, con extremo distal del catéter en vena cava superior.
IMPRESIÓN DIAGNÓSTICA: Aumento de tamaño de nódulos pulmonares, respecto a estudio previo.